Tomografía computada de tórax
Hallazgos: Tráquea y bronquios principales permeables. No se observan imágenes de condensación. Nódulo en vidrio esmerilado en el segmento apical del lóbulo superior derecho de 6 mm (imagen 76). Superficies pleurales sin alteraciones. Corazón de tamaño normal, no se identifica derrame pericárdico. Grandes vasos mediastínicos permeables, de calibre conservado. Origen común de la arteria carótida izquierda y del tronco arterial braquiocefálico, como variante anatómica. No se observan linfonodos mediastínicos aumentados de tamaño. Esqueleto torácico sin lesiones de aspecto agresivo. Implantes mamarios bilaterales, sin signos de complicación. Tiroides aumentada de tamaño, con pequeños nódulos hipodensos bilaterales.
Impresión: Nódulo en vidrio esmerilado del lóbulo superior derecho, de naturaleza indeterminada. Bocio nodular.